TC de tórax
ANTECEDENTES: Sd. Sobreposición AR- Esclerodermia difusa. Árbol traqueo-bronquial principal permeable. Pulmones adecuadamente insuflados, sin imágenes de condensación. Tenues opacidades en vidrio esmerilado de predominio subpleural y lóbulos inferiores, con estimación visual de un 20-30%.No se observa panal ni bronquiolectasias por tracción. Nódulo subsólido con densidad de vidrio esmerilado, de 7 mm de diámetro, en el segmento apical del lóbulo superior derecho (imagen 59). Superficies pleurales y pericardio sin alteraciones. Corazón de tamaño normal. Grandes vasos mediastínicos de trayecto y calibre normales. El tronco de la arteria pulmonar mide 26 mm. No se observan linfonodos mediastínicos aumentados de tamaño. Dilatación esofágica leve. Espondilosis dorsal.
Impresión diagnóstica: Hallazgos compatibles con EPID en relación a su enfermedad de base, probablemente NSIP. Nódulo pulmonar subsolido en el lóbulo superior derecho.